Informe de TC de tórax

Hallazgos:
Tráquea y bronquios principales permeables. Tubo endotraqueal a 49 mm de la carina. Leve derrame pleural derecho y laminar izquierdo, asociado a atelectasias parciales de ambos lóbulos inferiores. Nódulo sólido de bordes lisos de 4 mm localizado en el segmento inferior de la língula (Imagen 172). Otro pequeño nódulo de 2 mm localizado en el segmento lateral del lóbulo medio (Imagen 162) un nódulo subpleural de 8 mm localizado en el segmento superior del lóbulo inferior derecho (Imagen 164). No se identifican focos de condensación en los lóbulos pulmonares insuflados. No se observa derrame pericárdico. Corazón de tamaño normal. Calcificaciones en la válvula aórtica. Tronco de arteria pulmonar de calibre de 33 mm. Aorta de calibre conservado. Ateromatosis parcialmente calcificada aórtica. Catéter venoso central con extremo distal en unión cavo atrial. Catéter de alimentación con extremo distal en abdomen. No se identifican linfonodos mediastínicos mayores a 10 mm. No se observan lesiones óseas traumáticas ni destructivas.

Impresión diagnóstica:
Leve derrame pleural derecho y laminar izquierda asociada a atelectasias de ambos lóbulos inferiores. Nódulos pulmonares indeterminados. Dilatación del tronco de la arteria pulmonar. Ateromatosis aórtica